INFORME DE TC DE TÓRAX
HALLAZGOS: Árbol traqueo-bronquial principal permeable. Persisten los nódulos pulmonares sólidos, dos en el segmento anterior del lóbulo superior izquierdo, que miden 3 mm y 5 mm (imagen 77, 104), y uno en el segmento superior del lóbulo inferior derecho, que mide 6 mm (imagen 152), sin variación. Leve enfisema centrolobulillar. Pleura y pericardio sin alteraciones. Dilatación del arco aórtico distal, mide hasta 40 mm, sin cambios. Placas calcificadas aórticas y coronarias. Tronco arteria pulmonar de calibre normal. Corazón de tamaño normal. No se observan linfonodos mediastínicos aumentados de tamaño. Linfonodos paracardíacos izquierdo y derecho, sin cambios significativos No se observan lesiones óseas de aspecto agresivo.
IMPRESIÓN: Nódulos pulmonares sin cambios con respecto estudio previo. Resto del estudio sin variación.